Tomografía computada de tórax
Hallazgos: Vía aérea principal permeable. Secreciones mucosas en la tráquea. Tubo traqueal a 40 mm de la carina. Sonda enteral con extremo distal visualizado en abdomen. Leve disminución de densidad del foco de condensación del LSD. Aumento de la extensión de los focos de condensación en el LII. Condensación y atelectasia en el lóbulo inferior derecho, sin cambios significativos. Persisten algunas opacidades en vidrio esmerilado en el segmento ápico-posterior del LSI y en el lóbulo inferior derecho, donde además se observa engrosamiento septal. No se observa nódulos pulmonares. Ha aumentado el derrame pleural bilateral, actualmente es moderado. Se ha retirado el catéter multipropósito basal derecho. Leve derrame pericárdico. Corazón de tamaño normal. El tronco de la arteria pulmonar mide 29 mm. Placas de ateroma en el arco aórtico y arterias coronarias. Catéter venoso derecho con extremo distal en la vena cava superior. Adenopatías paratraqueales inferiores, de discreto menor tamaño. Secuelas traumáticas y postquirúrgicas de la columna dorsal sin variaciones.
Impresión: Aumento del derrame pleural bilateral, actualmente moderado. Leve disminución de tamaño y densidad de los focos de condensación del lóbulo superior derecho. Aumento de los focos de relleno alveolar del lóbulo inferior izquierdo. Signos de edema pulmonar. Resto del estudio sin cambios significativos.